Tomografía computada de tórax

Descripción de hallazgos:
Árbol traqueobronquial principal permeable. En tercio superior de la tráquea se observa algunas secreciones, que se movilizan con la tos. Engrosamiento bronquial difuso y trazas de enfisema centroacinar y paraseptal. No se observan focos de condensación ni nódulos sospechosos mayores de 4 mm. Superficies pleurales y pericardio sin alteraciones. Grandes vasos mediastínicos de calibre conservado. Placas ateromatosas mixtas y elongación de la aorta y de troncos supraaórticos. Tronco de la arteria pulmonar de calibre normal, mide 19 mm. Corazón de tamaño normal. Algunas calcificaciones en el plano del anillo mitral, valvular aórtico y en vasos coronarios. No identifico adenopatías mediastínicas. Esqueleto torácico sin lesiones agresivas evidentes. Cambios degenerativos multisegmentarios de la columna. Pequeña hernia hiatal con ascenso de la unión esofagogástrica, la que presenta aparente engrosamiento parietal. Nódulos tiroideos bilaterales de hasta 11 mm.

Impresión:
Trazas de enfisema pulmonar. Ateromatosis aortocoronaria y de vasos supraaórticos. Aparente engrosamiento parietal de la unión esofagogástrica, hallazgo a considerar en contexto de diagnóstico de referencia. Nódulos tiroideos.